Hallazgos:
Árbol tráqueo-bronquial principal permeable. Pulmones bien insuflados, sin imágenes de condensación. Nódulo sólido de 4mm., de aspecto triangular y bordes bien definidos, en segmento apical del LSD, sin variaciones significativas respecto a examen anterior. Leve enfisema pulmonar centrolobulillar. Grandes vasos mediastínicos de trayecto y calibre normales, La aorta ascendente mide 30 mm, y su porción descendente alcanza 21mm. El tronco de la arteria pulmonar mide 23 mm. No se observa derrame pleural. No se observa linfonodos mediastínicos aumentados de tamaño. Corazón de tamaño normal. Pequeño engrosamiento pericárdico focal anterior, sin cambios respecto a examen anterior.

Impresión diagnóstica:
Nódulo en el LSD sin cambios respecto a estudios previos. Leve enfisema pulmonar.